Hallazgos: Los numerosos nódulos pulmonares bilaterales han aumentado de tamaño significativamente con respecto a exámenes previos. Escasas imágenes de enfisema paraseptal. Corazón de tamaño normal. Calcificaciones en arterias coronarias. Tráquea y bronquios principales permeables. Estructuras vasculares mediastínicas de trayecto y calibre normales. Corazón de tamaño normal. No se observa derrame pleural.
Impresión: C de colon. Aumento de tamaño de las metástasis pulmonares.